TOMOGRAFÍA COMPUTADA DE TÓRAX
DESCRIPCIÓN DE HALLAZGOS: Examen limitado por artefacto de movimiento. En este contexto la aorta torácica impresiona de calibre conservado en todos sus segmentos. Algunas placas ateromatosas mixtas, con mayor compromiso del arco y aorta descendente. No se identifican flaps de disección ni hematomas intramurales. Algunas arterias bronquiales, menores de 2 mm. Tronco de la arteria pulmonar dilatado, mide 30 mm, con aparente menor representación del contraste en ramas segmentarias basales de lóbulo inferior derecho, que pudiera ser de más de origen artefactual que por defecto de flujo. Corazón aumentado de tamaño, con dilatación del VD. Disminución del espesor de la pared del VI en la región apical asociado a dilatación aneurismática. Ateromatosis de vasos coronarios. No se observa derrame pericárdico. Incontables adenopatías mediastínicas, hiliares, en cadena mamaria interna izquierda y pericardiofrénicas ipsilaterales. La mayor subcarinal de 18 mm. Severo derrame pleural izquierdo, con numerosos lóculos, los de mayor tamaño muestran un espesor de hasta 6cms. En particular no identifico engrosamientos pleurales nodulares en este estudio. Derrame pleural derecho laminar. Vía aérea principal permeable. Disminución de volumen de ambos campos pulmonares, mayor a izquierda. Engrosamiento de los septos, retículo y vidrio esmerilado asociado a la presencia de múltiples bronquiectasias y bronquiolectasias, de predominio en regiones posterior y basal de ambos lóbulos inferiores, más evidentes a derecha. Signos de panalización hacia las bases. También existen algunos pequeños focos de relleno alveolar. Calcificaciones parenquimatosas en región apical y lóbulo inferior izquierdos, que pudieran ser de origen secuelar. Atelectasia prácticamente total de la língula y del lóbulo inferior izquierdo. Bandas parenquimatosas en ambos lóbulos superiores. No se identifican lesiones óseas destructivas. Rasgo de fractura en quinto arco costal derecho, con signos de consolidación en evolución. Signos de daño hepático crónico, esplenomegalia y varices periesofágicas. Adenopatías en el hilio hepático de hasta 9 mm. Colecistolitiasis.
IMPRESIÓN: Severo derrame pleural izquierdo multiloculado, con atelectasia parcial del campo pulmonar izquierdo Derrame pleural derecho laminar. Signos de enfermedad pulmonar intersticial difusa fibrosante, con elementos de panalización. Algunos focos de relleno alveolar y en vidrio esmerilado bilateral, pudieran traducir sobreinfección. Cardiomegalia, con signos de infarto antiguo y dilatación de la región apical ventricular izquierda. Menor representación del árbol arterial pulmonar en segmentos basales derechos, de posible origen artefactual, parece menos por defecto de flujo. De estimarse necesario evaluar dirigidamente. Adenopatías mediastínicas e hiliares bilaterales y en cadena mamaria interna, inespecíficas. Ateromatosis aortocoronaria y de vasos supraaórticos. Dilatación del tronco de la arteria pulmonar, como signos de hipertensión pulmonar. Daño hepático crónico, esplenomegalia y varices periesofágicas. Colecistolitiasis.